Informe de TC de tórax
Descripción de hallazgos: Traquea y bronquios principales permeables, de calibre conservado. Pequeños nódulos calcificados en lóbulos superiores, el mayor de 7 mm en el segmento posterior del LSD. Líneas densas biapicales de aspecto residual. Bronquiectasias en el segmento basal posterior del LII asociado a signos de atrapamiento aéreo. Vasos mediastínicos de calibre conservado. La arteria pulmonar mide 24 mm, la aorta ascendente 20 mm y la descendente 25 mm. Calcificaciones parietales aorticas y de arterias coronarias. Áreas de leve engrosamiento pleural bilateral inespecíficos. No se observa derrame pleural. Linfonodo calcificado en hilio izquierdo de 6 mm. No se observan linfonodos mediastínicos, hiliares ni parietales aumentados de tamaño. Pericardio sin alteraciones. Corazón aumentado de tamaño. Electrodo marcapasos en VD. Estructura ósea conservada.
Impresión: Bronquiectasias en el LII con signos de bronquiolitis constrictiva. Nodulos pulmonares calcificados. Ateromatosis aortica y coronaria.